INFORME DE TC DE TÓRAX
DESCRIPCIÓN DE HALLAZGOS: Se logra adecuado contraste a nivel de arteria pulmonar y ramas segmentarias. No se observan defectos de llene sugerentes de trombos. Arteria pulmonar a nivel de la bifurcación de calibre normal. Cámaras cardiacas de tamaño normal, sin desviación de septo y con relación VD/VI menor a 1. Grandes vasos mediastínicos de trayecto y calibre normal. No se observa linfonodos mediastínicos aumentados de tamaño. Árbol tráqueo-bronquial principal permeable. Atelectasia de los segmentos basales y posteriores de ambos lóbulos inferiores. No se observan nódulos pulmonares. Derrame pleural laminar en ambas bases. Pneumoperitoneo. Nódulo tiroideo del istmo, de unos 10 mm.
IMPRESIÓN DIAGNÓSTICA: Examen negativo para tromboembolismo pulmonar. Atelectasia bibasal. Pneumoperitoneo.